Informe de TC de tórax
Hallazgos: La arteria pulmonar y sus ramas presentan adecuada opacificación tras la administración de medio de contraste. No se identifica defectos de llenado endoluminales sugerentes de trombos. El tronco de la arteria pulmonar mide 33 mm. de diámetro. La relación ventrículo derecho-izquierdo es menor a 1. Corazón aumentado de tamaño. Calcificación de las arterias coronarias. Engrosamiento de las paredes del ventrículo ijzquierda. Calcificación del anillo valvular aórtico. No se identifica derrame pericárdico. Aorta y sus ramas principales permeables con algunas calcificaciones parietales. Aumento del número y tamaño de linfonodos mediastínicos, los cuales llegan a medir hasta 14 mm. de diámetro. Condensación atelectásica de los segmentos basales de ambos lóbulos inferiores, secundario a derrame pleural bilateral de carácter moderado. Engrosamiento septal de aspecto liso a nivel bilateral. Aumento de grosor del intersticio axial peribroncovascular.
Impresión: Examen negativo para TEP. Derrame pleural bilateral de carácter moderado asociado a engrosamiento intersticial axial y periférico , compatible con edema pulmonar agudo. Signos de hipertensión pulmonar. Hipertrofia ventricular izquierda. Adenopatías mediastínicas (posiblemente en el contexto de congestión pulmonar crónica).